Informe de TC de tórax

Descripción de hallazgos:
Árbol tráqueo-bronquial principal permeable. Pulmones sin imágenes de condensación. Enfisema paraseptal y centrolobulillar leve en lóbulos superiores. Tenues opacidades micronodulares centrolobulillares de predominio en lóbulos superiores, posiblemente en relación a hábito tabáquico. Algunos nódulos pulmonares bilaterales de hasta 4 mm. Finas bandas atelectásicas basales izquierdas. No se observa derrame pleural. Grandes vasos mediastínicos de trayecto y calibre normales. Calcificaciones parietales aórticas. Corazón de tamaño normal. No se observa linfonodos mediastínicos aumentados de tamaño. Linfonodo hiliar izquierdo de 8 mm. Esqueleto torácico sin alteraciones. Calcificaciones hepáticas y esplénicas que pueden corresponder a granulomas. Leve dilatación de la vía biliar intrahepática izquierda y extrahepática, mide 9 mm en el colédoco. Quiste renal derecho de 69 mm.

Impresión diagnóstica:
Pequeños nódulos pulmonares bilaterales de naturaleza indeterminada. Enfisema pulmonar leve. Ateromatosis cálcica aórtica.